Informe de TC de tórax

Hallazgos:
Árbol traqueo-bronquial principal permeable. No se observa imágenes de condensación. Bandas atelectasicas subsegmentarias bibasales. Pequeños nódulos menores de 4 mm en el segmento medial del LM (imagen 106, 135), en el lateral del LM imagen (131, 137 y 147), en el segmento superior del LID (imagen 146), en el segmento basal medial del LID (imagen 185), en el basal lateral del LID (imagen 222), en el segmento superior del LII (imagen 130), en el segmento basal lateral del LII (imagen 140) y en el segmento basal posterior del LII (imagen 174). Superficies pleurales y pericardio sin alteraciones. Corazón de tamaño normal. Grandes vasos mediastínicos de trayecto y calibre normales. Placas parietales calcificadas en aorta No se observan linfonodos mediastínicos aumentados de tamaño. Restos del timo en el mediastino anterior. Adenopatias axilares y mamarias bilaterales de hasta 16 mm en el eje menor. Adenopatías cervicales inferiores bilaterales. Nódulos sólidos en el tejido celular subcutáneo de la pared torácica anterior, que miden hasta 10 mm en el eje menor. Esqueleto torácico sin lesiones infiltrativas evidentes.

Impresión:
Adenopatias axilares, cervicales inferiores y mamarias bilaterales que sugieren una enfermedad linfoproliferativa. Nódulo de pared torácica que pueden corresponder también a adenopatías. Pequeños nódulos pulmonares de naturaleza indeterminada. Atelectasias subsegmentarias bibasales. Ateromatosis aortica.